TC de tórax

Hallazgos:
Adecuado contraste de arteria pulmonar y de ramas principales. No se observa defectos de llene sugerentes de trombos. Tronco de la arteria pulmonar de calibre normal, mide 21 mm. Corazón de tamaño normal, con una relación ventrículo derecho-ventrículo izquierdo menor de 1. Aorta permeable y de calibre normal. Linfonodos mediastínicos de tamaño normal. Vía área central permeable. No se observa imágenes de condensación, derrame pleural ni neumotórax.

Impresión:
Examen sin evidencias de tromboembolismo pulmonar.